Tomografía computada de tórax

Hallazgos:
Árbol traqueo bronquial principal permeable. No se identifican imágenes categóricas de condensación. Tenues imágenes en vidrio esmerilado con patrón reticular, asociado, cortical de predominio de lóbulos inferiores mayor a izquierda, que impresiona estar determinado por hipoventilación y artefacto por movimiento respiratorio. Nódulo pulmonar sólido de 7 mm en segmento apical del lóbulo superior derecho (IMG 26). No se identifican otras lesiones nodulares de aspecto sospechoso. No se observa derrame pleural. Pericardio sin alteraciones. Corazón de tamaño normal. Ateromatosis de arterias coronarias. Grandes vasos mediastinos de calibre y trayecto normales. No se observa linfonodos mediastínicos aumentados de tamaño. Se identifica extenso componente lítico a nivel de la cabeza humeral, apófisis coracoides y glenoides escapular izquierda con compromiso de superficies articulares, asociado a extensa colección líquida de 86 x 126 mm que realza en forma periférica. Igualmente se observan lesiones líticas (erosiones) en articulación gleno-humeral derecha, esterno-clavicular izquierda, articulación del manubrio con el cuerpo esternal y costovertebrales.

Impresión:
Las lesiones óseas líticas descritas son compatibles con artropatía inflamatoria destructiva. El compromiso glenohumeral izquierdo puede corresponder a una artritis séptica. Nódulo pulmonar derecho de naturaleza indeterminada. Ateromatosis coronaria.